Tomografía computada de tórax

Descripción de hallazgos:
Examen técnicamente adecuado, con buena opacificación de la arteria pulmonar y sus ramas. No se observan defectos de llene endovasculares en el árbol arterial pulmonar compatibles con trombos. Tronco de la arteria pulmonar de 27 mm de diámetro. Relación VD/VI < 1. Ambos valores en rango normal. Grandes vasos mediastínicos de trayecto y calibre normales. Leve ateromatosis cálcica del arco aórtico. Catéter venoso central yugular derecho con su extremo en vena cava superior Adenopatías subaórtica y paratraqueal inferior derecha de hasta 17 mm, sin cambios significativos respecto a examen previo. Corazón de tamaño normal. Superficies pleurales y pericardio sin alteraciones. Árbol traqueo-bronquial principal permeable. Pulmones adecuadamente insuflados. Nódulos pulmonares de 9 mm en la región central del segmento anterior del LSI, de 9 mm en la región central del segmento anterior del LSD, sin cambios significativos respecto a examen previo. Esqueleto torácico sin lesiones. Lesión focal hepática de 60 mm de diámetro en el segmento VII, con aspecto de implante neoplásico secundario. Ascitis leve.

Impresión diagnóstica:
Examen sin evidencias de tromboembolismo pulmonar. Nódulos pulmonares que pueden corresponder a implantes secundarios, estables respecto a examen previo. Adenopatías mediastínicas, estables respecto a examen previo. Leve ateromatosis cálcica aórtica.